DESCRIPCIÓN DE HALLAZGOS: Tráquea permeable. Actualmente permeabilidad de bronquios fuentes. Reexpansión parcial del pulmón izquierdo, el que presenta áreas de relleno alveolar y opacidades en vidrio esmerilado, de predominio peribroncovasculares y en el lóbulo inferior. Fenómenos atelectásicos en el lóbulo inferior derecho. Leve derrame pleural derecho. Hidroneumotórax izquierdo. Tubo de drenaje izquierdo ingresando por hipocondrio izquierdo, con trayecto transabdominal y extremo situado en la región inferomedial del hemitórax ipsilateral. Algunos nódulos pulmonares de hasta 4 mm, en el lóbulo superior derecho. Opacidades alveolares periféricas apicales derechas y signos de disminución de volumen, presentes en estudio previo. Grandes vasos mediastínicos de calibre conservado. Corazón de tamaño normal. Calcificaciones a nivel mitral. Linfonodos mediastínicos menores de 10 mm. Reservorio de quimioterapia en pared torácica anterior izquierda, con catéter con extremo en vena braquiocefálica izquierda. Moderado enfisema de las partes blandas de la pared torácica izquierda. Múltiples lesiones líticas de la mandíbula y esqueleto torácico, sin variaciones.
IMPRESIÓN: Hidroneumotórax izquierdo. Opacidades de relleno alveolar pulmonares izquierdas. Leve derrame pleural derecho. Resto del estudio sin variaciones significativas.